Tomografía computada de tórax

Hallazgos:
Tráquea y bronquios permeables, de calibre conservado. Parénquima pulmonar de estructura normal, sin focos de condensación. Pequeños nódulos, uno a derecha y dos a izquierda, no mayores de 3 mm. No se observa derrame pleural. Grandes vasos del mediastino de trayecto y calibre conservado. Corazón de tamaño normal. Linfonodos hiliares y mediastínicos sin alteraciones. No se identifican lesiones óseas. Imagen quística de 17 mm en la región mamaria izquierda.